Informe de TC de tórax

Hallazgos:
Árbol traqueobronquial principal permeable. Engrosamiento de las paredes bronquiales en el lóbulo superior derecho. Enfisema paraseptal y centroacinar moderado en el lóbulo superior derecho, con distorsión de la arquitectura pulmonar habitual. No se observan focos de condensación ni nódulos pulmonares mayores de 5 mm. Bandas atelectásicas subsegmentarias en el segmento basal posterior del lóbulo inferior izquierdo. Opacidades reticulares periféricas de predominio posterior en los lóbulos inferiores y bronquiectasias por tracción en el segmento posterior del lóbulo superior derecho. Superficies pericárdicas sin alteraciones. Corazón de tamaño normal. Derrame pleural laminar a derecha y leve a izquierda, de densidad líquida. Grandes vasos mediastínicos de trayecto y calibre habitual. Ateromatosis cálcica aórtica y de vasos supraaórticos. Adenopatías paratraqueales inferiores de hasta 11 mm. Fracturas por aplastamiento de los cuerpos vertebrales T3, T5, T6 y T12.

Impresión:
Moderado enfisema paraseptal y centroacinar en el LSD. Engrosamiento de las paredes bronquiales en el LSD , sugerente de enfermedad de vía aérea. Tenues opacidades reticulares periféricas y algunos bronquiectasias por tracción, que podría estar en contexto de enfermedad pulmonar difusa, controlar. Derrame pleural bilateral mínimo a derecha y leve a izquierda. Ateromatosis cálcica aórtica y de vasos supraaórticos. Fracturas por aplastamiento de los cuerpos vertebrales T3, T5, T6 y T7.